TOMOGRAFÍA COMPUTADA DE TÓRAX
DESCRIPCIÓN DE HALLAZGOS: Vía aérea principal permeable, con secreciones en el lumen de la tráquea. No se observa focos de condensación ni nódulos pulmonares de carácter sospechoso. Leve enfisema pulmonar paraseptal. Opacidades reticulares subpleurales bilaterales de predominio basal, asociadas a algunas bronquiolectasias por tracción y tenue vidrio esmerilado, sin panalización. No se observa derrame pleural. Grandes vasos mediastínicos permeables y de calibre conservado. Corazón de tamaño normal. No se observa derrame pericárdico. Algunos linfonodos hiliares derechos aumentados de tamaño hasta 12 mm. Extensas adenopatías axilares y retropectorales izquierdas 32 mm. También hay algunas adenopatías cervicales inferiores izquierdas y supraclavicular izquierda de hasta 19 mm. Pequeña adenopatía paracardíaca derecha de 7 mm. Dilatación y leve engrosamiento parietal concéntrico de esófago distal. No se observa lesiones óseas infiltrativas.
IMPRESIÓN: Grandes adenopatías axilares, retropectorales, cervicales inferiores y supraclaviculares izquierdas. Adenopatías hiliares derechas. Signos de enfermedad pulmonar difusa con algunos elementos de fibrosis, con patrón de posible UIP. Leve enfisema pulmonar.